Tomografía computada de tórax
Hallazgos: Árbol traqueo-bronquial principal permeable. Disminución de volumen de pulmón izquierdo, secundario a lobectomía LII. Hidroneumotorax izquierdo de moderada cuantía asociado a foco de condensación atelectasico y opacidades en vidrio esmerilado en el segmento apico posterior izquierdo. Bandas atelectasicas subsegmentarias basales derechas No se observan nódulos > 4 mm. Superficie pericardio sin alteraciones. Corazón de tamaño normal. Grandes vasos mediastínicos de trayecto y calibre normales. Tronco de la arteria pulmonar mide 24mm. No se observan linfonodos mediastínicos aumentados de tamaño. En el 5° cuerpo vertebral, persiste imagen densa 5 mm, no agresiva, puede corresponder a un foco de enostosis, sin cambios
Impresión diagnóstica: Leve a moderado hidroneumotorax izquierdo asociado a foco de condensación en LSI Cambios postquirúrgicos de lobectomía inferior izquierda, reciente